Informe de TC de tórax
Descripción de hallazgos: Árbol tráqueo bronquial principal permeable. Las opacidades lineales y vidrio esmerilado presente en el examen previo no presenta cambios significativos. No se observa nuevos focos de condensación. No hay nódulos pulmonares sospechosos. Leve enfisema centrolobulillar. Grandes vasos mediastínicos de callibre y trayecto normal. El tronco de la arteria pulmonar mide 27 mm, la aorta ascendente 40 mm y la aorta descendente 30 mm. Calcificaciones parietales en aorta ascendente, arco y aorta descendente. No se observa derrame pericárdico ni derrame pleural. No hay linfonodos mediastínicos aumentados de tamaño. Corazón de tamaño normal. Ateromatosis calcificada de arterias coronarias. Esqueleto óseo sin alteraciones patológicas significativas. Reservorio de quimioterapia en hemotórax superior derecho con catéter a nivel de vena cava superior.
Impresión diagnóstica: Tomografía computada de tórax sin evidencias de diseminación secundaria. Las opacidades lineales y en vidrio esmerilado no presentan cambios significativos respecto a examen previo. Ateromatosis calcificada aórtica y coronaria. Leve dilatación de aorta ascendente. Leve enfisema pulmonar.